Hallazgos: Árbol tráqueo-bronquial principal permeable. Grandes vasos mediastínicos de trayecto y calibre normal. Pulmones bien insuflados, sin imágenes de condensación. Nódulo de 4 mm en segmento superior del LII. No se observa derrame pleural. No se observa linfonodos mediastínicos aumentados de tamaño. Corazón de tamaño normal. Adenopatía axilar izquierda mide hasta 10 mm. Cambios degenerativos columna dorsal.
Impresión: Nodulo pulmonar indeterminado del LII.